Tomografía computada de tórax
Hallazgos: Árbol traqueo-bronquial principal permeable, con cánula de traqueostomia bien situada. Escasas secreciones en el bronquio fuente derecho. Focos de condensación de mayor extensión que en estudio previo, comprometiendo actualmente todos los segmentos del LII, segmento apicoposterior del LSI, língula y segmentos basales del LID. Engrosamiento septal liso y opacidades en vidrio esmerilado perihiliares derechas. Moderado derrame pleural izquierdo. No se observa pericárdico. Corazón aumentado de tamaño a expensas de aurícula izquierda, sin cambios. Tronco de la arteria pulmonar de 26 mm de diámetro. Ateromatosis cálcica aortica leve. Disminución de calibre del tercio inferior de la vena yugular interna izquierda sugerente de secuela de trombosis. No se observa adenopatías mediastínicas. Linfonodos hiliares bilaterales, sin cambios. Catéter subclavio izquierdo con extremo distal en vena cava superior. Dos catéteres de pleurostomía tipo pigtail con extremos distales en espacios pleurales basales a derecha e izquierda respectivamente, sin cambios. Esqueleto torácico sin lesiones traumáticas ni infiltrativas evidentes. Sonda enteral con extremo distal visible en segunda porción del duodeno.
Impresión diagnóstica: Hallazgos compatibles con neumonía multifocal. Moderado derrame pleural izquierdo. Algunos signos de edema pulmonar. Crecimiento auricular izquierdo Ateromatosis cálcica aortica.